INFORME DE TC DE TÓRAX

ANTECEDENTES CLÍNICOS:
CA renal operado.

HALLAZGOS:
El nódulo lingular inferior (imagen 203) no presenta cambios, mide 4 mm. Un nódulo del segmento superior del lóbulo inferior derecho (imagen 108), presenta discreto aumento de tamaño, mide 5 mm (medía 3 mm). Los restantes nódulos pulmonares no presentan cambios Tráquea y bronquios principales permeables. No se observa linfonodos mediastínicos aumentados de tamaño. Corazón de tamaño normal. Pericardio fino.

IMPRESIÓN:
Control CA renal operado. Estabilidad del nódulo pulmonar lingular. Discreto aumento de tamaño del nódulo del lóbulo inferior derecho.